INFORME DE TC DE TÓRAX

HALLAZGOS:
Árbol tráqueo-bronquial principal permeable. Grandes vasos mediastínicos de trayecto y calibre normal. Pulmones bien insuflados, sin evidencias de condensación. Pequeño granuloma calcificado en el lóbulo superior izquierdo. No se observan nódulos pulmonares. No se observa derrame pleural. No se observan linfonodos hiliares o mediastínicos mayores a 10 mm. Dos linfonodos axilares izquierdos calcificados. Glándulas suprarrenales normales. Corazón de tamaño normal.

IMPRESIÓN:
Examen sin hallazgos sugerentes de diseminación secundaria intratorácica.